Descripción de hallazgos:
Árbol traqueo-bronquial principal permeable. Pulmones sin imágenes de condensación. No se observan nódulos sospechosos. Superficies pleurales y pericardio sin alteraciones. Corazón de tamaño normal. Grandes vasos mediastínicos de trayecto y calibre normales. No se observan linfonodos mediastínicos aumentados de tamaño. Imagen esclerótica en cabeza humeral izquierda compatible con foco de enostosis.

Impresión diagnóstica:
Examen sin evidencia de diseminación intratorácica de su enfermedad de base.